Informe de TC de tórax
Hallazgos: Examen limitado por movimiento. Árbol traqueo-bronquial principal permeable. Pulmones poco insuflados, con derrame pleural izquierdo y atelectasias subsegmentarias de los segmentos basales del LII. Nódulo calcificado de 5 mm en segmento anterior del LSD. No se observan imágenes de condensación Superficies pleurales y pericardio sin alteraciones. Corazón de tamaño normal. Grandes vasos mediastínicos de trayecto y calibre normales. Placas de ateroma calcificado en arco aórtico. Lesión de aspecto masiforme paravertebral izquierda retrocural, de 51 x 15 mm. Numerosos linfonodos axilares, en espacio prevascular, paraaórticos y retrocrurales aumentados de tamaño, el mayor axilar izquierdo de hasta 20 mm. Esqueleto torácico sin lesiones traumáticas ni infiltrativas evidentes. Incidentamente se observa esplenomegalia, un aneurisma calcificado de la arteria esplénica de 9 mm y numerosos implantes peritoneales de aspecto neoplásico.
Impresión diagnóstica: Derrame pleural izquierdo con atelectasia subsegmentarias de los segmentos basales izquierdos. Lesión de aspecto masiforme paravertebral retrocrural izquierda. Linfoadenopatías axilares, mediastínicas y retrocrural. Esplenomegalia e implantes peritoneales de aspecto neoplásico, en cortes visibles del abdomen.